TC de tórax

Hallazgos:
Adecuado contraste de la arteria pulmonar y sus ramas, sin identificarse defectos de llene sugerentes de trombos. Tronco arterial pulmonar de calibre normal. Cámaras cardíacas de tamaño conservado, no se observa trombos intracavitarios. Leve derrame pleural izquierdo, de discreta mayor cuantía. El resto del examen no muestra cambios significativos que consignar.